TC DE TÓRAX
HALLAZGOS: Examen técnicamente adecuado, con buena opacificación de arterias pulmonares y sus ramas. No se observan defectos de llene en el árbol arterial pulmonar compatible con trombo. Tronco de la arteria pulmonar de 24 mm de diámetro. Grandes cámaras cardíacas de tamaño normal, con relación VD/VI menor a uno. Grandes vasos mediastínicos de trayecto y calibre normal. Placas aórticas coronarias con calcificaciones parietales. No se observan linfonodos mediastínicos aumentados de tamaño. No se observa derrame pleural. Arbol traqueo-bronquial permeable con engrosamiento de paredes bronquiales. Existen múltiples bronquiectasias bilaterales, algunas con impactación mucosa de predominio en língula y lóbulo inferior izquierda. Ha disminuido la impactación mucosa del lóbulo inferior inferior izquierdo. Atelectasias de aspecto cicatricial que predomina en lóbulos superiores. Pulmones disminuidos de insuflación asociado a patrón de disminución en la atenuación en mosaico bilateral asociado a opacidades nodulares centrolobulillares bilaterales de morfología en árbol en brote similar a examen previo. Nódulos tiroideos el mayor en lóbulo tiroideo izquierdo que mide 7 mm. Lesión focal renal izquierda de 11 mm.
IMPRESIÓN: Examen sin evidencias de tromboembolismo pulmonar. Bronquiectasias y atelectasias bilaterales de aspecto cicatricial asociado a signos de obstrucción de la vía aérea distal (bronquiolitis constrictiva) Nódulos centrolobulillares bilaterales compatibles con bronquiolitis.